Informe de TC de tórax

Hallazgos:
Árbol tráqueo-bronquial principal permeable. Grandes vasos mediastínicos de trayecto y calibre normal. Pequeños nódulos pulmonares bilaterales de hasta 6 mm., sin variaciones. Finas bandas atelectásicas bibasales. No se observa derrame pleural. No se observa linfonodos mediastínicos aumentados de tamaño. Corazón de tamaño normal. Ateromatosis mixta de la aorta. Colelitiasis.

Impresión:
Pequeños nódulos pulmonares de naturaleza indeterminada. Ateromatosis aortica. Colelitiasis.